Tomografía computada de tórax

Descripción de hallazgos:
Examen técnicamente limitado por artefacto de movimiento. Tubo endotraqueal a 36 mm de la carina. Extensos focos de relleno alveolar que comprometen en forma difusa el pulmón derecho, con predominio en el lóbulo superior y medio, y en menor medida el pulmón izquierdo, que pudieran estar en contexto de contusión pulmonar, sin poder descartar hemorragia alveolar asociada. No se observan defectos de llene en el árbol arterial pulmonar compatibles con trombos. Tronco de la arteria pulmonar de 23 mm de diámetro. Cámaras cardiacas de tamaño conservado, con relación VD/VI < 1. Grandes vasos mediastínicos sin alteraciones. No se observan linfonodos mediastínicos aumentados de tamaño. Pericardio sin alteraciones. Fracturas del tercer, cuarto y quinto arco costales izquierdos, sin criterios de tórax volante.

Impresión:
Extensos focos de relleno alveolar en pulmón derecho, con menor compromiso izquierdo, probablemente en contexo de contusión pulmonar, sin poder descartar hemorragia alveolar o edema. Fracturas costales izquierdas.